TC DE TÓRAX

HALLAZGOS:
Árbol traqueo-bronquial principales permeables. No se observa focos de condensación. Banda atelectásica en LSI. No se identifica nódulos pulmonares mayores de 5 mm. Superficies pleurales sin alteraciones. Corazón de tamaño normal. Calcificaciones en la válvula aórtica. Grandes vasos del mediastino de calibre normal. Ateromatosis calcificada aórtica, supraaórtica y coronaria. Algunas varices adyacentes a la unión esofagogástrica. No se observa linfonodos mediastínicos mayores de 10 mm. No se observa lesión ósea traumática ni destructiva del esqueleto torácico. HALLAZGOS: Examen sin evidencia de diseminación intratorácica de primario conocido. Ateromatosis aortocoronaria.